TC de tórax

Hallazgos:
Traquea y bronquios principales permeables. En el parénquima pulmonar se observan varios nódulos compatibles con metástasis. Se definió tres de ellos, uno ubicado en el segmento posterior del lóbulo superior de 2,4 cm., otro ubicado en el segmento superior del lóbulo inferior de 1 cm. y otro ubicado cercano a la región hiliar izquierda en el lóbulo superior también de 1 cm. Al comparar con estudio previo se observa aumento de tamaño de estas 3 lesiones en forma significativa (la sumatoria de diámetros máximos es 17% mayor que en el estudio previo). No se observa aparición de otros nódulos pulmonares ni focos de condensación o signo de enfermedad intersticial. Grandes vasos de configuración y calibre conservado. Corazón de tamaño normal. No se observa linfonodos hiliares o mediastínicos aumentados de tamaño. Catéter venoso con extremo en vena cava.

Impresión diagnóstica:
Control de nódulos pulmonares de aspecto metastásico con evidencia de aumento de tamaño al comparar con estudio previo.